Tomografía computada de tórax
Descripción de hallazgos: Traquea y bronquios principales de calibre conservado Aorta, tronco de arteria pulmonar y vasos supraaorticos de calibre normal. Densidades lineales de aspecto residual en el lobulo medio y lobulo inferior derecho. Pequeño nódulo calcificado en el lobulo superior izquierdo, de aspecto benigno. No se observa focos de condensación ni derrame pleural No se observan linfonodos mediastinicos aumentados de tamaño Cavidades cardiacas sin alteraciones
Impresión: Sin signos sugerentes de diseminación intratoracica de su enfermedad de base.